TC de tórax
Antecedentes clínicos: Obs tromboembolismo pulmonar.
Hallazgos: En el territorio vascular pulmonar no se observan defectos de llene que sugieran trombos. El tronco de la arteria pulmonar de calibre conservado, mide 28 mm. Corazón de tamaño normal. La relación VD - VI es menor de 1. Calcificaciones en la válvula aórtica. Aorta torácica de trayecto y calibre normal. Placas de ateroma en la pared aórtica y en arterias coronarias. Tráquea y bronquios permeables. No se identifican focos de condensación o nódulos mayores de 3 mm. Ascenso del hemidiafragma derecho. Algunas opacidades hipoventilatorias posteriores bilaterales. Estructura ósea sin lesiones destructivas o infiltrativas. Lesiones focales hepáticas.
Impresión: Examen sin hallazgos sugerentes de tromboembolismo pulmonar.